Tomografía computada de tórax
Hallazgos: Tráquea y bronquios permeables y de calibre normal. Linfonodos en ambas cisuras mayores. Nódulo de 3 mm en segmento posterior del lóbulo superior derecho. No se observa focos de consolidación pulmonar. Superficies pleurales normales. Grandes vasos de configuración normal. La aorta ascendente mide 35 mm y la aorta descendente 29 mm. El tronco de la arteria pulmonar principal mide 24 mm. Placas de calcio en la arteria descendente anterior. Corazón de tamaño normal. Pericardio sin alteraciones. No se observa linfonodos mediastínicos aumentados de tamaño ni masas mediastínicas. En especial, en la región mediastínica superior no se observa alteraciones. Hemitiroidectomía derecha. Nódulos tiroideos en el istmo y en el lóbulo izquierdo de hasta 16 mm. Linfonodos cervicales visibles de tamaño normal.
Impresión: Pequeño nódulo pulmonar derecho de naturaleza indeterminada. Ateroesclerosis de arterias coronarias. Hemitiroidectomía derecha. Nódulos tiroideos.